INFORME DE TC DE TÓRAX

HALLAZGOS:
Árbol traqueo-bronquial principal permeable. No se observa imágenes de condensación. Bandas atelectásicas en língula y segmento posterior de LID. Nódulo pulmonar de 4 mm ubicado en el segmento anterior de LSD (Imagen 107). Granulomas calcificados hasta 3 mm, benignos. Superficies pleurales y pericardio sin alteraciones. Corazón de tamaño normal. Calcificaciones coronarias. Defecto de llene central en la rama de la arteria pulmonar segmentaria posterior del lóbulo superior derecho, compatible con trombo, en este estudio no angiográfico. No se observa otros defectos de llene en ramas de la arteria pulmonar. Resto de vasos mediastínicos de calibre y trayecto normales. Calcificación de la pared del tronco braquiocefálico. No se observa linfonodos mediastínicos ni axilares aumentados de tamaño. Esqueleto torácico sin lesiones traumáticas ni infiltrativas evidentes.

IMPRESIÓN:
Tromboembolismo pulmonar de aspecto agudo segmentario del LSD, sin signos de sobrecarga del ventrículo derecho. Nódulo pulmonar en LSD, de naturaleza indeterminada.